TC DE TÓRAX

DESCRIPCIÓN DE HALLAZGOS:
Aorta torácica de calibre y trayecto conservados en todos sus segmentos, sin imágenes sugerentes de disección. No se observan defectos de llene en el árbol arterial pulmonar compatibles con trombos. Tronco de la arteria pulmonar de 23 mm de diámetro. Grandes vasos mediastínicos sin alteraciones. Cámaras cardiacas de tamaño conservado, con relación VD/VI < 1. No se observan linfonodos mediastínicos aumentados de tamaño. Superficies pleurales y pericardio sin alteraciones. Árbol traqueo-bronquial principal permeable. Pulmones adecuadamente insuflados, sin imágenes de condensación ni nódulos. Esqueleto torácico sin lesiones traumáticas ni infiltrativas evidentes.

IMPRESIÓN:
Examen sin hallazgos de significado patológico, en particular no se observan signos de disección aórtica.